TC DE TÓRAX
DESCRIPCIÓN DE HALLAZGOS: Examen técnicamente adecuado, con opacificación apropiada de la arteria pulmonar y sus ramas. Defectos de llenado centrales en ramas subsegmentaria lingular superior. Tronco de la arteria pulmonar mide 26 mm de diámetro. Cámaras cardiacas de tamaño conservado, con relación VD/VI < 1. Aorta permeable y de calibre normal. Árbol traqueo-bronquial principal permeable. No se observan focos de condensación ni nódulos de aspecto sospechoso. Atelectasias subsegmentarias en ambos lóbulos inferiores. No se observa derrame pleural ni pericárdico. Adenopatías axilares bilaterales, algunas redondeadas y en mayor número a derecha, de hasta 12 mm. Dos adenopatías epipericárdicas de hasta 7 mm. No se observan linfonodos mediastínicos mayores de 10 mm. Esqueleto torácico sin lesiones de aspecto agresivo. Nódulo tiroideo para ístmico derecho de 24 mm. Persiste severa dilatación de la vía biliar intrahepática, similar a lo descrito en RM de abdomen de julio pasado.
IMPRESIÓN: Tromboembolismo pulmonar subsegmentario lingular, de aspecto agudo y sin signos de sobrecarga derecha. Adenopatías epipericárdicas y axilares, de naturaleza indeterminada. Nódulo tiroideo derecho. Severa dilatación de la vía biliar intrahepática similar a RM abdomen de julio pasado.